TC de tórax

Descripción de hallazgos:
Se obtiene contraste adecuado de la arteria pulmonar y sus ramas. No se observa defectos de llene sugerentes de trombos. Cámaras cardíacas de tamaño normal. Relación ventrículo derecho - ventrículo izquierdo menor a 1. Importante ascenso de la cúpula frénica derecha. No se observa focos de condensación. Bandas atelectásicas en el lóbulo inferior derecho secundario al ascenso diafragmático. Escasas imágenes de enfisema paraseptal fundamentalmente en los lóbulos superiores. No se observa derrame pleural.